Descripción de hallazgos: Árbol traqueo-bronquial principal permeable. Pulmones adecuadamente insuflados, sin imágenes de condensación ni nódulos mayores a 3 mm. Atelectasias segmentarías y subsegmentarias basales bilaterales. Superficies pleurales y pericardio sin alteraciones. Corazón de tamaño normal. Grandes vasos mediastínicos de trayecto y calibre normales. No se observan linfonodos mediastínicos aumentados de tamaño. Fractura del séptimo arco costal derecho, a nivel posterolateral, con rago oblicuo, sin desplazamiento significativo.
Impresión diagnóstica: Fractura del séptimo arco costal derecho Atelectasias segmentarías y subsegmentarias basales bilaterales.